Informe de TC de tórax
Hallazgos: Árbol traqueo-bronquial permeable. No se observa imagen de condensación. Nódulos de 6 mm en el segmento apical del lóbulo superior derecho, de 5 mm en el segmento lateral del lóbulo medio, 4 mm en el segmento medial del lóbulo medio, de 2 mm en el segmento basal anterior del lóbulo inferior derecho y de 3 mm en língula superior (Imágenes 47, 143, 147, 136 y 130, respectivamente) Nódulo calcificado pulmonar apical derecho, benigno. Superficie pleural y pericardio sin alteraciones. Corazón de tamaño normal Grandes vasos mediastínicos de calibre y trayecto normal. No se observa linfonodos mediastínicos de tamaño mayor a 10 mm. Esqueleto sin lesiones traumáticas ni infiltrativas.
Impresión diagnóstica: Nódulos pulmonares bilaterales de naturaleza indeterminada.